Tomografía computada de tórax
Antecedentes: Marcapasos definitivo DDD implantado recientemente. Obs perforación VD.
Hallazgos: Árbol traqueobronquial principal permeable. No se observa imágenes de condensación ni nódulos sospechosos. Superficies pleurales lisas. No se observa derrame pericárdico. Corazón de tamaño normal. Ateromatosis cálcica de arterias coronarias Grandes vasos de trayecto y calibre normales. Ateromatosis cálcica de la raíz aórtica, arco aórtico y aorta descendente. Marcapasos en la región pectoral izquierda con electrodos continuos con extremos distales en aurícula y VD, en especial no se observa signos sugerentes de perforación. No se observa adenopatías mediastínicas. Esqueleto torácico sin lesiones traumáticas ni destructivas.
Impresión diagnóstica: Ateromatosis cálcica aortocoronaria.